Informe de TC de tórax

Hallazgos:
Árbol tráqueo-bronquial principal permeable. Pequeño traqueocele posterolateral derecho. Pulmones hipoinsuflados, con ascenso del hemidiafragma derecho. Atelectasias subsegmentarias en lóbulos inferiores, mayores a derecha. Derrame pleural laminar derecho. No se observa neumotórax. Grandes vasos mediastínicos de trayecto y calibre normales. Drenaje venoso anómalo del lóbulo superior derecho, desembocando en el cayado de la vena ácigos. No se observa linfonodos mediastínicos aumentados de tamaño. Corazón de tamaño normal. Nódulos tiroideos bilaterales de densidad heterogénea, el mayor a izquierda de 23 mm con extensión al mediastino superior. .

Impresión diagnóstica:
Derrame pleural laminar derecho. Bocio nodular endotorácico. Drenaje venoso anómalo del lóbulo superior derecho.